TC de tórax
Descripción de hallazgos: Tráquea y bronquios principales permeables, de calibre normal. Pulmones con múltiples focos de condensación y opacidades en vidrio esmerilado, algunas redondeadas, de predominio periférico y que comprometen todos los lóbulos. Enfisema paraseptal leve, mayor en ápice derecho. No se observa derrame pleural ni neumotórax. Adenopatía paratraqueal inferior derecha de 10mm. El resto de los linfonodos mediastínicos menores de 10 mm. Corazón de tamaño normal. Pericardio fino, sin derrame. Calcificación en vasos coronarios izquierdos. Grandes vasos mediastínicos de trayecto y calibre normal. Fina placa calcificada en arco aórtico. Esqueleto torácico sin lesiones infiltrativas ni traumáticas evidentes. Disminución difusa de la densidad del parénquima hepático.
Impresión diagnóstica: Hallazgos descritos son altamente sugerentes de neumonía por covid 19. Enfisema pulmonar. Ateromatosis coronaria y aórtica. Esteatosis hepática.